Informe de TC de tórax
Hallazgos: La lesión en el lóbulo superior derecho se observa de menor tamaño al comparar con estudio anterior, actualmente los diámetros son de 4.2 x 3.4 cm (antes medía 5.3 x 3.8). En el lóbulo inferior derecho persisten las imágenes de impactación mucosa de la vía aérea (broncoceles),. Pequeño nódulo en el segmento superior del lóbulo inferior izquierdo, de 4 mm, sin variaciones. No se han agregado otras alteraciones pulmonares. En el mediastino los grandes vasos presentan configuración y calibre normal. Ateromatosis aórtica. Linfonodo mediastínico aumentado de tamaño de 1.2 cm de diámetro, también sin variaciones. Corazón de tamaño normal.
Impresión: Carcinosarcoma operado. Lesión aparentemente congénita del lóbulo superior derecho y broncoceles. Pequeño nódulo pulmonar izquierdo, sin cambios. Ateromatosis aórtica. No han aparecido otros hallazgos al comparar con examen previo